Tomografía computada de tórax

Hallazgos:
Árbol traqueo bronquial principal permeable. Se observa un nódulo en vidrio esmerilado en el segmento apical del lóbulo superior derecho de 26 mm de diámetro mayor, con un componente sólido peribronquial. esta lesión aumentado de tamaño al comparar con el estudio anterior, medía 23,4 mm en este mismo eje. Pequeños nódulos pulmonares bilaterales descritos en examen previo, de aspecto inespecífico, sin cambios. No se identifica derrame pleural ni neumotórax. Superficies pleurales y pericardio sin alteraciones. Corazón de tamaño normal. Grandes vasos mediastínicos de trayecto y calibre conservados. No se observan adenopatías mediastínicas ni hiliares. Esqueleto torácico sin lesiones traumáticas ni infiltrativas evidentes. Espondilosis dorsal. Discopatias multisegmentarias. Catéter de quimioterapia con reservorio en la región supraclavicular izquierda con extremo distal del catéter proyectado en tronco venoso braquio cefálico izquierdo.

Impresión:
Nódulo subsólido del lóbulo superior derecho, con un componente sólido asociado, de mayor tamaño que en examen previo. Pequeños nódulos sólidos bilaterales sin cambios.